TC de tórax

Hallazgos:
En el territorio vascular pulmonar no se observan defectos de llene que sugieran tromboembolismo. El troncote la arteria pulmonar mide 2.9 cm. La relación ventrículo derecho-ventrículo izquierdo es menor a 1. No se observa linfonodos hiliares o mediastínicos aumentados de tamaño. Tráquea y bronquios principales permeables y de calibre normal. En el parénquima se observan aumento de densidad en vidrio esmerilado bilateralmente de distribución peribronquial y periférico, mayor en las regiones medias. Nódulo pulmonar en el segmento superior del lóbulo superior derecho de 1.3 cm Enfisema pulmonar mayor en las regiones superiores de ambos pulmones. No se observa derrame pleural. En esqueleto axial se observan lesiones líticas concordantes con el diagnóstico primario.

Impresión diagnóstica:
Examen negativo para tromboembolismo pulmonar. Las alteraciones visualizadas en el parénquima sugieren toxicidad a bortezomib. Se sugiere descartar enfermedad infecciosa oportunista. Nódulo pulmonar derecho de aspecto tomográfico indeterminado. Podría estar en el mismo contexto de toxicidad.